Tomografía computada de tórax

Hallazgos:
Buena opacificación de la arteria pulmonar y sus ramas. Se observa un trombo de morfología aguda a nivel de la arteria interlobar, del lóbulo medio, segmentos basales del LID y segmento lateral del LII de mayor extensión que en estudio previo. Tronco de la arteria pulmonar de 18 mm de diámetro. Cámaras cardiacas de tamaño conservado, con relación VD/VI < 1. Grandes vasos mediastínicos sin alteraciones. No se observan linfonodos mediastínicos aumentados de tamaño. Superficies pleurales y pericardio sin alteraciones. Árbol traqueo-bronquial principal permeable. Pulmonar con patrón en mosaico de perfusión. Opacidades de morfología lobulada del segmento basal posterior del LID, asociadas a vidrio esmerilado periférico que impresiona corresponder bronquiectasia varicosa asociada a impactación mucosa de mayor tamaño que en estudio previo. Opacidad asociada a vidrio esmerilado en el segmento medial del LM. Escasas atelectasias subsegmentarias periféricas de los segmentos apicales. Esqueleto torácico sin lesiones traumáticas ni infiltrativas evidentes.

Impresión:
Tromboembolismo pulmonar de la arteria interlobar, de la rama lobar para el LM, segmentos basales del LID y basal lateral del LII, de mayor extensión con respecto al examen anterior. Pulmones con patrón en mosaico de perfusión, que puede estar en el contexto de TEP crónico Bronquiectasia varicosa del segmento basal posterior del LID con impactación mucosa.